Tomografía computada de tórax
Hallazgos: Árbol tráqueo-bronquial principal permeable. Grandes vasos mediastínicos de trayecto y calibre normal. El tronco de la arteria pulmonar mide 31 mm. Pulmones bien insuflados, múltiples opacidades perihiliares y apicales superiores en vidrio esmerilado, de predominio a derecha. Imagen de condensación en relación al bronquio del lóbulo medio. Múltiples nódulos bilaterales que miden de 3 a 7 mm distribuidos aleatoriamente, bien definidos, de características inespecíficas. Imágenes cicatriciales apicales, de predominio a izquierda, con una cavitación que mide 29 x 19 mm, con efecto de retracción sobre el pulmón adyacente. Bandas atelectásicas basales bilaterales. Discreto engrosamiento pleural basal izquierdo, probablemente en relación a fenómenos cicatriciales. No se observa derrame pleural. Algunas adenopatías mediastínicas, la mayor de ellas mide 13 mm en su diámetro menor, presenta forma normal y presencia de hilio graso. Corazón de tamaño normal.
Impresión: Múltiples opacidades perihiliares en vidrio esmerilado, que sugieren hemorragia alveolar. Pequeños nódulos pulmonares bilaterales de aspecto indeterminado. Imágenes cicatriciales apicales, con cavitación en ápice izquierdo, probablemente en relación a secuelas de TBC. Pequeñas bandas atelectásicas basales bilaterales. Adenopatías mediastínicas. Aumento de calibre de la arteria pulmonar.